Tomografía computada de tórax
Hallazgos: Árbol traqueo-bronquial principal permeable. Ascenso de diafragma derecho. No se ve imágenes de condensación ni nódulos sólidos mayores a 3 mm Superficies pleurales y pericardio sin alteraciones. No hay derrame pleural Corazón de tamaño normal. Grandes vasos mediastínicos de trayecto y calibre normales. Aorta ascendente mide 35 mm, la aorta descendente de 23 mm y el tronco de la arteria pulmonar de 28 mm. Presenta ateromatosis aortica con calcificaciones marginales. No se observan linfonodos mediastínicos aumentados de tamaño. Esqueleto torácico sin lesiones sospechosas.
Impresión: Sin evidencias de diseminación intratoracica. Ateromatosis aortica.